Hallazgos:
Árbol traqueo-bronquial principal permeable. Ascenso del hemidiafragma. Atelectasias posteriores basales en ambos campos pulmonares y calcificaciones intraparenquimatosas. No se observa focos de condensación. No se observan nódulos mayores a 4 mm. No se observa derrame pleural ni derrame pericárdico. Corazón de tamaño normal. Ventrículo derecho aumentado de tamaño. Arteria pulmonar de 37 mm. Resto de vasos mediastínicos de calibre y trayecto normal. No se observa linfonodos mediastínicos aumentados de tamaño. Espondilosis dorsal multisegmentaria. Fractura costal izquierda antigua.

Impresión:
Signos de hipertensión pulmonar. Atelectasias basales en lóbulos inferiores y lóbulo medio.